TC de tórax

Hallazgos:
Cánula de traqueostomía bien posicionada. Valoración del parénquima pulmonar limitado por artefacto de movimiento respiratorio. Tráquea y bronquios centrales permeables. En el parénquima pulmonar no reconozco áreas de condensación, hay bandas parenquimatosas planas posiblemente atelectásicas en ambos lóbulos inferiores. Derrame pleural bilateral de leve cuantía. Aorta torácica de calibre normal, con calcificaciones en el arco. Arteria pulmonar de calibre conservado y permeable en la región central. Corazón de tamaño normal, no hay derrame pericárdico. Esófago con sonda en su interior con extremo distal dirigido al abdomen. Múltiples fracturas costales en distintas etapas de evolución bilaterales, la mayoría parcialmente consolidadas. Fracturas vertebrales flexo-compresivas de los cuerpos D9, D10 y L1, con esclerosis lo que sugiere que no son recientes.

Impresión:
Múltiples fracturas costales y vertebrales flexo-compresivas. Atelectasias bibasales. Leve derrame pleural bilateral.